TC de tórax

Hallazgos:
Árbol tráqueo-bronquial principal permeable, se ha retirado el tubo endotraqueal. Grandes vasos mediastínicos sin cambios. Se aprecia un aumento de la cantidad líquido y gas en mediastino anterior, con la presencia de una colección hidroaérea de 2.5 x 1.9 x 4.1 cm. en sus diámetros transverso, antero posterior y craneocaudal respectivamente. Persisten los cambios inflamatorios adyacentes. Derrame pleural bilateral, de mayor cuantía a derecha, donde se identifican signos de loculación y aparicion de pequeño neumotórax Atelectasias bibasales sin cambios. Se ha retirado uno de los dos tubos de drenaje pleural; El que persiste ingresa por la pared costal anterolateral derecha, con extremo distal a nivel del segmento posterior del lóbulo superior derecho. Aumento del enfisema de partes blandas derechas en relación a pleurostomía. Se ha retirado la sonda enteral. No se observa linfonodos mediastínicos aumentados de tamaño. Drenaje cervical anterior sin cambios Resto del estudio sin cambios significativos.

Impresión:
Control de mediastinitis, con aumento de la cantidad de líquido y gas en mediastino anterior Aumento del derrame pleural a derecha, con signos de loculación y del enfisema de partes blandas en la pared toracica derecha.